TC DE TÓRAX
HALLAZGOS: Aorta torácica de calibre y trayecto conservados en todos sus segmentos. No se identifican hematomas, flaps de disección, áreas de estenosis ni placas de ateroma. Válvula aórtica tricúspide, de grosor conservado. Las medidas de la raíz aortica son: Anillo valvular: 21 x 24 mm. Porción sinusal: 27 mm. Unión sino tubular 24 mm. Aorta ascendente tubular 28 mm. Vasos coronarios se observan permeables en sus segmentos proximales. Corazón de tamaño normal. El ventrículo izquierdo en 4 cámaras tiene un diámetro diastólico de 42 mm y sistólico de 25 mm. La pared septal mide 9 mm y la pared posterior 8 mm. El tracto de salida del ventrículo izquierdo es normal. Ambos aurículas de tamaño normal. Aurícula derecha de 14 cm² y la aurícula izquierda de 16 cm². Septo interauricular hiperlaxo, sin demostrar paso del medio de contraste a través del foramen oval por este método estudio. No se observan trombos intracavitarios evidentes. Tronco de la arteria pulmonar de calibre normal, mide 24 mm de diámetro. Superficie pleural y pericardio sin alteraciones. Árbol traqueo-bronquial principal permeable. No se observa imágenes de condensación ni nódulos sospechosos. No se identifican linfonodos mediastínicos aumentados de tamaño. Esqueleto torácico sin lesiones traumáticas ni destructivas evidentes.
IMPRESIÓN: Examen sin hallazgos patológicos significativos.